TC de tórax

Descripción de hallazgos:
Nódulos pulmonares sin cambios al comparar con estudios anteriores. No se observan nuevos nódulos. No se observa foco de condensación. Superficies pleurales normales. Grandes vasos de configuración y calibre conservado. Corazón de tamaño normal. Linfonodos mediastínicos sin alteración.

Impresión:
Nódulos pulmonares estables al comparar con estudios previos.